Informe de TC de tórax

Hallazgos:
Aumento del diámetro antero posterior del tórax, secundario a hipercifosis dorso lumbar. Tráquea y bronquios principales de calibre conservado y permeable. Aorta, tronco de arteria pulmonar y vasos supraaórticos de calibre conservado y permeable. Pequeñas placas de ateromatosis cálcica en aorta ascendente. Corazón de tamaño normal. No se observan linfonodos mediastínicos aumentados de tamaño. Esófago intra-torácico sin alteraciones. Hernia hiatal por deslizamiento. Parénquima pulmonar de adecuada densidad. En el segmento lateral del lobulo medio se observa pequeños focos de aumento de densidad en vidrio esmerilado asociado bronquiloectasia e imágenes quísticas subpleurales. No se observan nódulos ni focos de condensación. No se observa derrame pleural ni neumotórax. Leve vidrio esmerilado difuso en lóbulo medio.

Impresión diagnóstica:
Focos de vidrio esmerilado asociado a pequeñas bronquiloectasias en lobulo medio que pudiera corresponder a origen infeccioso. Atelectasias lineales bibasales. Ateromatosis cálcica aórtica. Hernia hiatal por deslizamiento